ANTECEDENTES: Secuelas de TBC. No se cuenta con exámenes previos.
HALLAZGOS: Tráquea y bronquios principales permeables. Engrosamiento difuso de las paredes bronquiales y algunas bronquiectasias cilíndricas y varicosas en las bases pulmonares, con ocupación del lumen por contenido hipodenso. Focos de condensación y nódulos centrolobulillares, algunos con morfología en “árbol en brote”, que comprometen los segmentos posterior del lóbulo superior derecho, basales del lóbulo inferior izquierdo y casi la totalidad de los lóbulos medio e inferior derecho. También hay algunos focos de tenues de vidrio esmerilado en el lóbulo superior izquierdo. Leve enfisema pulmonar paraseptal. Derrame pleural laminar izquierdo. Grandes vasos mediastínicos de calibre normal. Calcificaciones parietales aórticas. Corazón de tamaño conservado. Calcificaciones en arterias coronarias. Linfonodos mediastínicos paratraqueales inferiores bilaterales, subaórticos, subcarinales e hiliares derechos aumentados de tamaño hasta 11 mm. No se observa lesiones óseas de aspecto agresivo. Hernia hiatal por deslizamiento.
IMPRESIÓN: Hallazgos compatibles con neumonía y bronquiolitis infecciosa multifocal. Considerar como posibilidad diagnóstica etiología TBC. Adenopatías mediastínicas bilaterales e hiliares derechas. Ateromatosis aortocoronaria. Enfisema pulmonar. Hernia hiatal.